Hallazgos:
Árbol traqueo bronquial principal permeable. Pulmones adecuadamente insuflados. No se observa foco de condensación ni nódulos pulmonares sospechosos. Superficies pleurales y pericárdica sin alteraciones. Corazón de tamaño normal. Grandes vasos mediastínicos de trayecto y calibre normales. El tronco de la arteria pulmonar mide 20mm. No se observan linfonodos mediastínicos o hiliares aumentados de tamaño. Esqueleto óseo sin lesiones de aspecto traumático ni infiltrativo. Lesiones óseas escleróticas con densidad mayor a 1000UH de 4mm en la cabeza humeral derecha, sugerentes de focos de enostosis. Sin cambios. Reservorio de quimioterapia yugular derecho con extremo distal en la vena cava superior.

Impresión:
Sin evidencias de diseminación secundaria torácica.